Tomografía computada de tórax

Hallazgos:
Examen técnicamente adecuado, con buena opacificación de la arteria pulmonar y sus ramas. No se observan defectos de llene en el árbol arterial pulmonar compatibles con trombos. Tronco de la arteria pulmonar de 27 mm de diámetro. Cámaras cardiacas de tamaño conservado, con relación VD/VI < 1. Grandes vasos mediastínicos sin alteraciones. No se observan linfonodos mediastínicos aumentados de tamaño. Superficies pleurales y pericardio sin alteraciones. Leve derrame pleural bilateral, asociado a atelectasias basales bilaterales pasivas. Árbol traqueo-bronquial principal permeable. Esqueleto torácico sin lesiones. Catéter venoso central con extremo distal en unión de tronco braquiocefálico derecho y vena cava superior. Esplenomegalia y leve ascitis.

Impresión:
Examen sin evidencias de tromboembolismo pulmonar. Leve derrame pleural bibasal asociado a atelectasias pasivas. Esplenomegalia y leve ascitis.